Descripción de hallazgos: Examen técnicamente adecuado, con buena opacificación de la arteria pulmonar y sus ramas. No se observan defectos de llene en el árbol arterial pulmonar compatibles con trombos. Tronco de la arteria pulmonar de 30 mm de diámetro, con una relación Ap/Ao < 1. Cámaras cardiacas de tamaño conservado, con relación VD/VI < 1. Grandes vasos mediastínicos sin alteraciones. No se observan linfonodos mediastínicos aumentados de tamaño. Aumento del derrame pleural laminar derecho actualmente leve. Persiste leve derrame laminar izquierdo. Pericardio sin alteraciones. Árbol traqueo-bronquial principal permeable. Condensación del lóbulo inferior derecho asociada a opacidades en vidrio esmerilado de menor extensión que en estudio previo. Han aparecido bandas atelectásicas subsegmentarias basales izquierdas. Esqueleto torácico sin lesiones. Hallazgos abdominales sin cambios.
Impresión diagnóstica: Examen sin evidencias de tromboembolismo pulmonar. Disminución de tamaño de la condensación del LID conocida. Aumento del leve derrame pleural bilateral, mayor a derecha. Aparición de bandas atelectásicas subsegmentarias basales izquierdas. Restos sin cambios.